TC de tórax
Hallazgos: Árbol traqueo-bronquial principal permeables. No se identifican imágenes de condensación ni nódulos. Superficies pleurales y pericardio sin alteraciones. Corazón de tamaño normal. Grandes vasos mediastínicos de calibre y trayecto conservados. No se identifican linfonodos mediastínicos aumentados de tamaño. Esqueleto torácico sin lesiones óseas traumáticas ni destructivas evidentes. Espondilosis dorsal multisegmentaria. Pequeña hernia hiatal por deslizamiento sin signos de complicación.
Impresión: Sin evidencia de diseminación torácica. Hernia hiatal.